Hallazgos: Tráquea y bronquios permeables. Los nódulos pulmonares bilaterales no han cambiado al comparar con estudio previo. No han aparecido otros nódulos. No se observa derrame pleural. No se observan lesiones óseas.
Impresión: Pequeños nódulos pulmonares sin cambios al comparar con estudio anterior.